Informe de TC de tórax

Hallazgos:
Vía aérea principal permeable. No se observa focos de condensación. Nódulo pulmonar sólido de 6 mm en segmento basal lateral de lóbulo inferior izquierdo (imagen 112). Pequeñas opacidades nodulares pulmonares periféricas de 4 mm en lóbulo medio y segmento lingular inferior. No se observa derrame pleural. Grandes vasos mediastínicos de calibre conservado, con algunas placas de ateroma hipodensas parietales aórticas. Corazón de tamaño conservado. Algunos linfonodos mediastínicos menores de 10 mm. Hernia hiatal por deslizamiento.

Impresión:
Pequeños nódulos pulmonares bilaterales de naturaleza indeterminada. Ateromatosis aórtica. Hernia hiatal por deslizamiento.